DESCRIPCIÓN DE HALLAZGOS: Árbol tráqueo-bronquial principal permeable. Catéter de quimioterapia vía subclavia izquierda con extremo distal en vena cava superior. Grandes vasos mediastínicos de trayecto y calibre normal. Pulmones bien insuflados, sin sombras de condensación. Nódulos pulmonares descritos en examen previo sin variaciones significativas de tamaño. No han aparecido nuevos nódulos. No se observa derrame pleural. No se observa linfonodos mediastínicos aumentados de tamaño. Corazón de tamaño normal. Ateromatosis aórtica y de arterias coronarias. Colelitiasis. Imagen hipodensa de 7 mm en el riñón derecho de aspecto quístico.
IMPRESIÓN DIAGNÓSTICA: Nódulos pulmonares bilaterales sin variaciones respecto a examen previo. Ateromatosis aórtica y de arterias coronarias. Colelitiasis.